Tomografía computada de tórax

Descripción de hallazgos:
Tráquea y bronquios centrales permeables. Persisten múltiples nódulos pulmonares, entre los cuales se compara: El nódulo del lóbulo superior derecho, segmento anterior, cavitado, que en estudio previo medía 34 x 24 mm actualmente mide 33 x 24 mm. La opacidad alargada en el segmento apical del lóbulo superior derecho que en el estudio previa medía 30 mm actualmente mide 29 mm. Opacidad plana lingular que en estudio previo medía 22 mm, en el estudio actual mide 21 mm. En el segmento ántero-medial del lóbulo inferior izquierdo no se encontró nódulos en el estudio presente ni tampoco en el estudio precedente. En el segmento posterior del lóbulo inferior izquierdo se encontró que el nódulo descrito de 8 mm actualmente mide 10. Hay un nódulo del segmento lingular inferior que en el estudio actual mide 11 mm (serie IV imagen 106) que en el estudio precedente medía 3 mm y otro nódulo basal posterior del lóbulo superior izquierdo que en estudio actual mide 7 mm. (serie 4 imagen 133), en el estudio precedente medía 3 mm. No ha variado el enfisema pulmonar. En el mediastino no se demostró adenopatías. Corazón y grandes vasos de calibre y trayecto normal. Hipertrofia de arterias bronquiales. No hay derrames pleural ni pericárdico.

Impresión diagnóstica:
Control de neoplasia pulmonar diseminada, con múltiples nódulos pulmonares con aspecto implantes secundarios, de comportamiento heterogéneo, si bien la mayoría se encuentra estable, llama la atención la presencia de dos nódulos descritos que han aumentado considerablemente de tamaño (lóbulo inferior izquierdo y língula).